TC de tórax
Descripción de hallazgos: Corazón de tamaño normal. La aorta ascendente es de calibre normal, mide 29mm de diámetro, presenta finas calcificaciones a nivel de unión sinotubular. Arco aórtico de calibre normal, con moderada calcificación de su cara superior. Calcificación leve de la aorta descendente. Ateromatosis calcificada de arterias coronarias. Tronco de la arteria pulmonar de calibre normal, mide 26 mm. Árbol traqueo-bronquial principal permeable. Campos pulmonares sin imágenes de condensación ni nódulos mayores a 5 mm. Leve derrame pericárdico de distribución anterior. No se identifica derrame pleural. No se observan linfonodos mediastínicos aumentados de tamaño. Esqueleto torácico sin lesiones traumáticas ni infiltrativas evidentes.
Impresión diagnóstica: Ateromatosis calcificada de aorta torácica y coronarias, según lo descrito. No se observa calcificación del área de canulación de la aorta ascendente. Leve derrame pericárdico.